Hallazgos:
Tráquea y bronquios permeables. Tubo traqueal bien situado. Moderado neumotórax derecho. Tubo de drenaje pleural en la región basal derecha, apoyado sobre la superficie diafragmática. Condensación y atelectasia en el lóbulo inferior derecho. La condensación del lóbulo superior derecho ha evolucionado hacia la formación de cavitaciones e imágenes aéreas de pared fina (neumatocele), algunos de ellos de ubicación periférica y en relación con el árbol bronquial. Persiste condensación en el lóbulo superior que compromete actualmente principalmente el segmento posterior y apical. En el hemitórax izquierdo no se observan focos de condensación. Leve derrame pleural izquierdo, laminar. Grandes vasos mediastínicos de trayecto y calibre conservado. Corazón de tamaño normal. Leve cantidad de líquido pericárdico. Linfonodos mediastínicos levemente aumentados de tamaño. Extenso enfisema en las partes blandas de la pared torácica bilateral, mayor a derecha. Líquido libre intraabdominal.

Impresión:
Condensación cavitada en el lóbulo superior derecho con formación de neumatoceles. Atelectasia y condensación en el lóbulo inferior derecho. Leve a moderado neurmotórax derecho. Extenso enfisema en las partes blandas de la pared torácica.